Tomografía computada de tórax

Descripción de hallazgos:
Vía aérea principal permeable. Cavitación de 23 mm, ubicada en el segmento apical de lóbulo superior derecho y dos cavitaciones de 7 y 17 mm ubicados en el segmento anterior del mismo lóbulo base de asocian a un tenue halo con atenuación en vidrio esmerilado. Múltiples focos de condensación bilaterales, alguno de ellos cavitados, el mayor de ellos ubicado en el segmento posterior de lóbulo superior derecho. Leve derrame pleural bilateral. Corazón de tamaño normal. No se reconoce derrame pericárdico. Grandes vasos mediastínicos de calibre y trayecto conservados. Linfonodos mediastínicos levemente aumentados de tamaño. Esqueleto sin lesiones infiltrativas ni traumáticas.

Impresión diagnóstica:
Cavitaciones y múltiples focos de condensación bilaterales, que puede corresponder a una neumonía multilobar cavitada. En el diagnóstico diferencial se sugiere considerar una vasculitis con poliangeitis. Se recomienda control. Leve derrame pleural bilateral.